INFORME DE TC DE TÓRAX
HALLAZGOS: Árbol traqueo bronquial principal permeable. Pulmones bien insuflados. Placa pleuropulmonar apical derecha de aspecto cicatricial. No se observan imágenes de condensación ni nódulos sospechosos. Superficies pleurales y pericardio sin alteraciones. Corazón de tamaño normal. Grandes vasos mediastínicos de trayecto y calibre normales. Calcificaciones en arco aórtico, arteria subclavia izquierda y ramas abdominales de la aorta. No se observan linfonodos mediastínicos aumentados de tamaño. No se observan lesiones esqueleto torácico. Pequeño nódulo hipodenso tiroideo derecho de 4 mm.
IMPRESIÓN: Examen sin evidencias de diseminación intratorácica. Pequeño nódulo tiroideo derecho.